Hallazgos: Traquea y bronquios permeables. Traquea con aumento del diámetro anteroposterior hallazgo que se observa en caso de enfermedad bronquial obstructiva. Engrosamiento bronquial basal bilateral y leve dilatación. Enfisema pulmonar centro lobulillar difuso. Numerosos nódulos pulmonares bilaterales, los que varían en tamaño entre 4 y 16 mm., bilaterales, el mayor de ellos ubicado en el lóbulo medio adyacente a la superficie diafragmática. No se observan focos de condensación ni derrame pleural. Grandes vasos de trayecto y calibre conserado. Placa de ateroma calcificada en la pared aórtica y en arterias coronarias. Linfonodos mediastínicos levemente aumentados de tamaño, especialmente paratraqueales y en la ventana aorto pulmonar, de hasta 12 mm. de diámetro menor. Glándula tiroides aumentada de tamaño en el lóbulo izquierdo.
Impresión diagnóstica: Enfisema pulmonar. Signos inflamatorios bronquiales y leve dilatación en las regiones basales. Numerosos nódulos pulmonares bilaterales compatibles con metástasis. Arterioesclerosis aórtica y de arterias coronarias.